TOMOGRAFÍA COMPUTADA DE TÓRAX
DESCRIPCIÓN DE HALLAZGOS: Árbol traqueo-bronquial principal permeable. Extenso enfisema centroacinar, panlobulillar y paraseptal bilateral, de predominio derecho y en lóbulos superiores. No se observan focos de condensación ni nódulos sospechosos. Superficies pleurales y pericardio sin alteraciones. Corazón de tamaño normal. Ateromatosis coronaria. Grandes vasos mediastínicos de trayecto normal. Leve aumento de calibre del tronco de la arteria pulmonar, mide 31 mm. Ateromatosis aortica. No se observan linfonodos mediastínicos aumentados de tamaño. Esqueleto torácico sin lesiones traumáticas ni infiltrativas evidentes.
IMPRESIÓN DIAGNÓSTICA: Enfisema pulmonar. Aumento de calibre del tronco de la arteria pulmonar. Ateromatosis aórtica y coronaria.